TC DE TÓRAX

HALLAZGOS:
Traquea y bronquios principales permeables. En el parénquima pulmonar no se observan nódulos ni focos de condensación. Superficies pleurales normales. Corazón y grandes vasos de tamaño y configuración normal. Timo de tamaño normal para la edad del paciente. El índice de Haller es de 2.